TC de tórax
Hallazgos: Tráquea y bronquios permeables, de calibre normal. Parénquima pulmonar sin focos de condensación. Signos de leve enfermedad pulmonar intersticial caracterizada por opacidades lineales periféricas en ambas bases. No se observan signos de atrapamiento aéreo ni nódulos. No se observa derrame pleural. Grandes vasos de trayecto y calibre conservado. Corazón de tamaño normal. Pericardio sin alteraciones. Linfonodos hiliares y mediastínicos normales.
Impresión: Discreto patrón intersticial basal que pudiera corresponder a una enfermedad intersticial inicial.